TC de tórax
Hallazgos: Árbol tráqueo-bronquial principal permeable. No se observa imágenes de condensación. Atelectasias subsegmentarias en segmentos basales. Nódulos calcificados (imagen 62 e imagen 122) y nódulo sólido de 2 mm en LSD (imagen 132), sin cambios. No han aparecido nódulos sospechosos. Engrosamientos pleurales bilaterales y calcificaciones compatibles con cambios post pleurodesis, sin variaciones. Pericardio sin alteraciones. Corazón de tamaño normal. Ateromatosis de aorta, de vasos supraaórticos y arterias coronarias. Placa ateromatosa parcialmente calcificada y estenosis mayor al 75% en origen de la arteria subclavia derecha, con adecuado flujo hacia distal, sin cambios significativos. El linfonodo retrotraqueal derecho de igual tamaño (10 mm). Aumento de tamaño de algunas adenopatías axilares izquierdas, las cuales miden 12 y 13 mm (anteriormente 8 y 11 mm, respectivamente). Las descritas en el estudio previo se han mantenido de similar tamaño 19, 13 y 11 mm. Aumento de tamaño de adenopatias axilares derechas miden 12 y 8 mm (previamente 5 y 5 mm). Adenopatía retrocrural derecha de mayor tamaño mide 11 mm (previamente 7 mm). Aumento de tamaño de la adenopatía hiliar derecha mide 17 mm (previamente 12 mm). Esqueleto óseo torácico sin lesiones infiltrativas. Espondilosis dorsal multisegmentaria. Tornillo de osteosíntesis en cabeza humeral derecha. Reservorio de quimioterapia en región pectoral izquierda con extremo distal en el tronco venoso braquiocefálico izquierdo.
Impresión: Control de Ca ovárico, con aumento en el tamaño de las adenopatías axilares bilaterales, hiliar derecha y crural derecha. Resto del estudio sin cambios significativos.